Tomografía computada de tórax

Hallazgos:
Árbol traqueo-bronquial principal permeable. No observo focos de condensación ni nódulos pulmonares de carácter sospechoso.. Áreas de retículo subpleural y vidrio esmerilado en todos los lóbulos pulmonares, de predominio basal asociado a bronquiectasias por tracción. Pequeños focos de panalización en los segmentos anterior del lóbulo superior izquierdo y basal lateral del lóbulo inferior izquierdo. Algunos focos fibróticos son de distribución peribroncovascular en la base izquierda. Además, se observa un patrón en mosaico pulmonar bilateral, con áreas parcheadas de vidrio esmerilado y algunos lobulillos de menor densidad y menor calibre de los vasos. Estos hallazgos no han variado significativamente respecto de examen previo. Superficies pleurales y pericardio sin alteraciones. Leve dilatación de la aorta ascendente, mide 40 mm. El tronco de la arteria pulmonar mide 29 mm. Corazón de tamaño normal. Calcificaciones en arterias coronarias. No se observan linfonodos mediastínicos aumentados de tamaño. Algunos linfonodos calcificados parcialmente. Pequeña hernia hiatal por deslizamiento. No se observan lesiones óseas de aspecto agresivo.

Impresión:
Enfermedad pulmonar difusa fibrosante, con patrón indeterminado, estable. Hernia hiatal. Ateromatosis coronaria.